TC de tórax

Hallazgos:
Árbol tráqueo bronquial principal permeable. En el segmento basal posterior del lóbulo inferior izquierdo persiste masa de forma irregular, cavitada, que mide 53 x 37 mm, y contacta la pleura diafragmática, con broncograma en su interior, con un tenue halo de vidrio esmerilado. Al comparar con estudio anterior, no presenta variaciones significativas. Nódulo de 2 mm. en el segmento lingular inferior, sin cambios con respecto a examen previo. Pleura y pericardio sin alteraciones. Corazón de tamaño conservado. Grandes vasos mediastínicos de trayecto y calibre dentro de límites normales. No se identifican linfonodos mediastínicos mayores de 10 mm. Esqueleto torácico sin lesiones traumáticas o destructivas evidentes.

Impresión:
Lesión cavitada persistente en lóbulo inferior izquierdo de similar tamaño respecto a examen previo, que pudiese corresponder a una lesión neoplásica. Se sugiere estudio histológico.